Hallazgos: Árbol traqueo bronquial principal permeable. Pequeño foco ocupación del espacio aéreo en el segmento medial del LID, de 10 mm su, que no estaba presente en estudio previo No se observan imágenes de condensación. Se ha desarrollado una atelectasia subsegmentaria del lóbulo medio, con engrosamiento bronquial escasos nódulos periféricos. No han aparecido nódulos de aspecto sospechosos. Bronquiectasias, tenues patrón reticular y opacidades centro lobulillares en LM y LSD, sin cambios. Enfisema centrolobulillar sin cambios. Superficies pleurales y pericardio sin alteraciones. Corazón de tamaño normal. Grandes vasos mediastínicos de calibre y trayecto conservado. Placas ateromatosas calcificadas de pared aórtica. No se observan linfonodos mediastínicos aumentados de tamaño. No se observa lesiones óseas destructivas. Reservorio de quimioterapia en tejido subcutáneo sobre el pectoral mayor izquierdo, con catéter cuyo extremo distal se encuentra en vena braquio cefálica izquierda. Moderada cantidad de aerobilia, de aspecto postquirúrgico.
Impresión diagnóstica: Atelectasia parcial del LM asociado a engrosamiento bronquial y un pequeño foco ocupación de espacio aéreo en LID, hallazgos con mayor probabilidad de origen inflamatorio. Examen sin hallazgos sugerentes de diseminación de primario conocido.